Informe de TC de tórax

Hallazgos:
Árbol traqueo-bronquial principal permeable. Pulmones sin imágenes de condensación. Nódulo en el segmento apicoposterior del LSUI de 3 mm (imagen 57), y de 4 mm en el segmento basal lateral de LII (imagen 192), sin variaciones en comparación con examen previo. En El nódulo apical derecho se observa como una opacidad alargada en este control, de aspecto benigno. Superficies pleurales y pericardio sin alteraciones. Corazón de tamaño normal. Grandes vasos de calibre y trayecto normales. No se observan linfonodos mediastínicos mayores de 10 mm. Esqueleto torácico sin lesiones traumáticas ni infiltrativas. Foco de enostosis cabeza humeral izquierda. Catéter de quimioterapia en pared torácica izquierda con extremo distal en vena cava superior. Disminución de calibre del tronco venoso braquiocefálico izquierdo que sugiere secuelas de trombosis. Nódulo tiroideo izquierdo sin cambios.

Impresión diagnóstica:
Nódulos pulmonares bilaterales estables.